Tomografía computada de tórax

Hallazgos:
Ateromatosis cálcica aórtica y coronaria. Calcificación del anillo valvular aórtico. Dilatación de aorta ascendente con un diámetro mayor de 4,3 cm. Árbol traqueo bronquial principal permeable. Nódulo pulmonar calcificado de 2 mm en el segmento anterior del lóbulo superior izquierdo. Nódulo calcificado de 3 mm en el segmento basal lateral del lóbulo inferior izquierdo. Nódulo no calcificado de 4 mm en el segmento ápico posterior del lóbulo superior izquierdo. Nódulo no calcificado de 2 mm hacia el tercio superior de la cisura mayor izquierda. Nódulo pulmonar no calcificado de 2 mm en el segmento apical del lóbulo superior derecho. No se observan focos de condensación pulmonar. No hay signos de derrame pleural ni neumotórax. No se observan adenopatías mediastínicas. Quistes de aspecto simple en el riñón derecho, el mayor de ellos de 3.5 cm. No se visualiza la vesícula biliar. Clips de colecistectomía.

Impresión diagnóstica:
Nódulos pulmonares calcificados bilaterales, de aspecto benigno. Nódulos pulmonares bilaterales, de aspecto indeterminado. Se sugiere controlar. Ateromatosis cálcica de la aorta y de arterias coronarias descendente anterior y circunfleja. Dilatación de aorta ascendente.